INFORME DE TC DE TÓRAX

HALLAZGOS:
Tráquea y bronquios centrales permeables, no observo lesiones endobronquiales. Compromiso pulmonar difuso caracterizado por áreas corticales de panalización que comprometen las regiones anteriores del lóbulo medio, língula y lóbulos inferiores, sin compromiso de los senos costofrénicos. Escasas áreas de aumento de la densidad en vidrio esmerilado asociadas a opacidades reticulares finas. Nódulo de 4 mm en el segmento basal posterior del lóbulo inferior izquierdo, nódulo periférico de 4 mm en estos mismos segmentos a nivel del seno costofrénico. En el mediastino no se demuestra adenopatías, la aorta presenta calcificaciones abundantes, mantiene calibre normal. La arteria pulmonar tiene un diámetro aumentado hasta los 3,4 cm. Corazón de tamaño normal. Pericardio fino. Esófago torácico de características tomográficas normales.

IMPRESIÓN DIAGNÓSTICA:
Enfermedad pulmonar difusa con abundante fibrosis, se bien de distribución no característica, el patrón es concordante con UIP. Dos nódulos pulmonares de aspecto indeterminado en lóbulo inferior izquierdo. Extensa ateromatosis calcificada de la aorta torácica.